TC de tórax

Hallazgos:
Tráquea y bronquios principales permeables. Engrosamiento intersticial reticular de predominio subpleural y con un gradiente ápico basal, de mayor magnitud que en estudios previos con algunos tenues focos de relleno alveolar bibasales. También se identifican bronquiolectasias por tracción bilaterales. Atelectasias subsegmentarias bibasales. Tenue mosaico de perfusión. Suturas pulmonares en la base del hemitórax derecho, sin cambios. No se observa derrame pleural ni pericárdico. Leve cardiomegalia. Aumento del calibre del tronco de la arteria pulmonar, mide 35 mm, sin cambios significativos. Placa de ateroma calcificadas aórticas y de arterias coronarias. Adenopatías paratraqueales derechas de hasta 12 mm sin cambios significativos. Pequeña hernia hiatal. Catéter venoso de hemodiálisis con extremo en vena cava inferior, sin cambio de posición significativo. Secuela de fracturas costales bilaterales.

Impresión:
Enfermedad pulmonar intersticial difusa con elementos de fibrosis, de mayor magnitud en estudios previos, con algunos tenues focos de relleno alveolar bibasales. Signos de hipertensión pulmonar. Leve cardiomegalia. Ateromatosis aórtica y de arterias coronarias. Secuelas de fracturas costales bilaterales.